TC de tórax

Descripción de hallazgos:
Vía aérea principal permeable. Compromiso parenquimatoso pulmonar difuso caracterizado por extenso vidrio esmerilado bilateral, de predominio periférico, de distribución en parche y mayor en los lóbulos inferiores. No se observa nódulos pulmonares sospechosos ni imágenes quísticas. Dos nódulos pulmonares de 3 mm en los segmentos lateral del lóbulo medio (imagen 97) y basal lateral del lóbulo inferior izquierdo (imagen 119). No se observa derrame pleural. Banda atelectásica basal izquierda. Grandes vasos mediastínicos permeables y de calibre conservado. Cámaras cardíacas de tamaño normal. Linfonodos cervicales inferiores, mediastínicos y axilares bilaterales levemente aumentados de tamaño. Linfonodo hiliar derecho de 10 mm. Esqueleto torácico sin lesiones destructivas.

Impresión:
Vidrio esmerilado bilateral según lo descrito compatible con diagnóstico de referencia. Linfonodos mediastínicos y axilares bilaterales e hiliar derecho levemente aumentados de tamaño.